TC de tórax

Descripción de hallazgos:
Examen técnicamente adecuado, con buena opacificación de la arteria pulmonar y sus ramas. No se observan defectos de llene en el árbol arterial pulmonar compatibles con trombos. Tronco de la arteria pulmonar de 20 mm de diámetro. Cámaras cardiacas con relación VD/VI < 1. Grandes vasos mediastínicos sin alteraciones. No se observan linfonodos mediastínicos aumentados de tamaño. Superficies pleurales y pericardio sin alteraciones. Árbol traqueo-bronquial principal permeable. Pulmones adecuadamente insuflados, sin imágenes de condensación ni nódulos mayores de 4 mm. Finas atelectasias subsegmentarias basales y en las porciones declives de ambos pulmones. Esqueleto torácico sin lesiones traumáticas ni infiltrativas evidentes. Hernia de Bochdalek derecha con contenido adiposo, sin signos de complicación. Lesiones quísticas del hígado de leve mayor tamaño.

Impresión:
Examen sin evidencias de tromboembolismo pulmonar.